Tomografía computada de tórax
Hallazgos: Corazón y vasos mediastínicos de calibre y trayecto normal, leve calcificación aórtica y coronaria. No se evidencian derrames pleural ni pericárdico. No hay adenopatías mediastínicas. Tráquea y bronquios principales permeables. Parénquima pulmonar parcialmente insuflados, presenta nódulos pulmonares bilaterales, los de mayor tamaño un nódulo de 5 mm en lóbulo inferior derecho (imagen 123) y nódulo 4 mm en lóbulo superior izquierdo (imagen 118), foco de fibrosis posicional adyacente a osteofitos en lóbulo inferior derecho.
Impresión: Nódulos pulmonares de aspecto indeterminado. Discreta calcificación aórtica y coronaria.